INFORME DE TC DE TÓRAX

HALLAZGOS:
Árbol traqueo-bronquial principal permeable. Pulmones adecuadamente insuflados, sin imágenes de condensación. Pequeños nódulos pulmonares, al menos cuatro, el mayor de ellos en la língula de 4 mm (imagen 87). Superficies pleurales y pericardio sin alteraciones. Corazón de tamaño normal. Grandes vasos mediastínicos de trayecto y calibre normales. No se observan linfonodos mediastínicos aumentados de tamaño. Esqueleto torácico sin lesiones traumáticas ni infiltrativas evidentes. Diafragma de aspecto normal. Como hallazgo incidental se identifica una lesión de aspecto quístico en el lóbulo hepático derecho, mide 9mm.

IMPRESIÓN DIAGNÓSTICA:
Pequeños nódulos pulmonares inespecíficos.